Informe de TC de tórax

Descripción de hallazgos:
Árbol traqueo-bronquial principal permeable. Pulmones moderadamente insuflados. Focos de opacidad en vidrio esmerilado asociado a atelectasias bibasales y zona de decúbito. Superficies pleurales y pericardio sin alteraciones. Corazón de tamaño normal. Grandes vasos mediastínicos de trayecto y calibre normales. No se observan linfonodos mediastínicos aumentados de tamaño. Esqueleto torácico sin lesiones traumáticas ni infiltrativas evidentes.

Impresión:
Áreas de vidrio esmerilado basal bilateral que pueden estar en contexto de contusión pulmonar leve.